Informe de TC de tórax
Descripción de hallazgos: Árbol tráqueo-bronquial principal permeable. Progresión de la enfermedad intersticial difusa fibrosante conocida, con aumento de retículo, mayor panalización anterior y bronquiectasias por tracción, más evidentes en la língula y los segmentos basales del lóbulo inferior izquierdo, también hay aumento de las condensaciones periféricas de los lóbulos superiores. Trazas enfisema centrilobulillar, sin cambios. No se observa nódulos de morfología sospechosa. Superficies pleurales y pericardio sin alteraciones. No se observa derrame pleural. Elementos de sutura subpleurales derechas. Dilatación del tronco de la arteria pulmonar, mide 39 mm. Corazón de tamaño aumentado, a expensas de las cámaras derechas. Pequeñas placas ateromatosas calcificadas aórticas. El resto de los grandes vasos mediastínicos presentan calibre y trayecto normales. Adenopatía hiliar derecha de 13 mm, sin cambios. No se observan lesiones traumáticas ni destructivas del esqueleto torácico. Cambios degenerativos de la columna dorsal. Pequeña hernia hiatal. Cuerpo extraño de densidad metálica en el tejido celular subcutáneo de la región pectoral izquierda, sin cambios.
Impresión: Enfermedad intersticial difusa fibrosante, que ha progresado en comparación a estudio previo. Signos de hipertensión pulmonar. Adenopatía hiliar derecha.